Informe de TC de tórax
Hallazgos: Examen técnicamente adecuado, con buena opacificación de la arteria pulmonar y sus ramas. No se observan defectos de llene en el árbol arterial pulmonar compatibles con trombos. Tronco de la arteria pulmonar de 23 mm de diámetro. Cámaras cardiacas de tamaño conservado, con relación VD/VI < 1. Grandes vasos mediastínicos sin alteraciones. No se observan linfonodos mediastínicos aumentados de tamaño. Superficies pleurales y pericardio sin alteraciones. Árbol traqueo-bronquial principal permeable. Pulmones adecuadamente insuflados, sin imágenes de condensación ni nódulos sospechosos mayores de 3 mm. Pequeña burbuja en el tejido subcutáneo adyacente al músculo recto anterior en el cuadrante superior derecho del abdomen ¿post procedimiento? Cambios degenerativos de la columna dorsal baja.
Impresión diagnóstica: Examen sin evidencias de tromboembolismo pulmonar.